Tomografía computada de tórax

Hallazgos:
Tráquea y bronquios de calibre normal, permeables. Tubo endotraqueal a 38 mm de carina. Derrame pleural bilateral moderado con atelectasia parcial de los lóbulos inferiores. No se identifica áreas de condensación. Nódulo calcificado en apical de lóbulo superior derecho de 3 mm a benigno. No se observa nódulos sospechosos. Corazón de tamaño normal. Arteria pulmonar de calibre conservado. Aorta de calibre y trayecto normales. Catéteres venosos yugulares bilaterales con extremo distal en vena cava superior. No se identifica adenopatías mediastínicas ni axilares. No se identifica lesiones óseas destructivas. Signos de edema del tejido adiposo de regiones supraclavicular derecha y cervical inferior bilateral.

Impresión diagnóstica:
Moderado derrame pleural bilateral.